Hallazgos: Traquea y bronquios permeables. No hay condensación ni derrame pleural. Pequeño nódulo calcificado en segmento basal posterior izquierdo de 2 mm, sin cambios. Quiste enfisematoso pulmonar en lóbulo superior izquierdo de 13 mm, sin cambios respecto a examen previo. Banda atelectásica basal izquierda sin cambios. Superficies pleurales y pericárdica sin alteraciones. Corazón de tamaño normal. Calcificación en el anillo de la válvula mitral. Grandes vasos mediastínicos de calibre y trayecto conservado. Aorta ascendente mide 34 mm, descendente 23 y tronco de la arteria pulmonar 29 mm. Ateromatosis aórtica y de vasos coronarios. Los ganglios mediastínicos visibles en estudio anterior no presentan cambios. Adenopatía retrocrural izquierda, de 6 mm, también sin cambios respecto a examen previo. Esófago dilatado, con contenido en su extensión intratorácica. No se observa lesiones óseas destructivas. Reservorio de quimioterapia en partes blandas de aspecto anterior de hemitórax derecho con catéter con extremo distal en vena cava superior.
Impresión: Ganglios mediastínicos sin cambios al comparar con examen anterior. Ateromatosis aórtica y de arterias coronarias.